Informe de TC de tórax
Hallazgos: Se obtuvo buena representación del tronco y las ramas de la arteria pulmonar. No se observa defectos de llenado sugerentes de trombo en arteria pulmonar y ramas principales. Calibre del tronco de la arteria pulmonar alcanza 2,1 cm. La relación entre el diámetro del ventrículo derecho y el ventrículo izquierdo es menor a 1. Leve derrame pericardico. Reflujo de medio de contraste hacia venas hepáticas. Aorta y ramas principales con algunas placas de ateroma calcificadas parietales. Derrame pleural bilateral de carácter leve a moderado asociado a condensaciones atelectásicas de ambas bases pulmonares. Nódulos pulmonares en segmento anterior de lóbulo superior derecho, al menos dos en segmento medial de lóbulo medio, segmento lateral del mismo lóbulo y al menos tres en segmento superior de lóbulo inferior derecho de hasta 9 mm de diámetro. A izquierda se observa uno en segmento ápicoposterior de lóbulo superior, al menos dos en segmento anterior del mismo lóbulo, dos en segmento inferior de la língula y uno en el segmento superior del lóbulo inferior, los mayores de hasta 9 mm de diámetro. Numerosos linfonodos mediastínicos aumentados en numero y tamaño, algunos de ellos con centro hipodenso, formando conglomerados subcarinales que miden hasta 46 mm de diámetro. En región abdominal alta se observa adenopatías del ligamento gastrohepático y peripancreáticas.
Impresión diagnóstica: Examen negativo para TEP. Leve derrame pericardico. Signos de insuficiencia cardiaca derecha. Ateromatosis calcica de la aorta. Derrame pleural bilateral de carácter leve a moderado. Nódulos pulmonares bilaterales asociados a adenopatías mediastínicas y abdominales altas ¿Implantes secundarios? ¿Síndrome linfoproliferativo? Se sugiere complementar con TC de abdomen y pelvis con contraste.